TC de tórax
Descripción de hallazgos: Tráquea y bronquios de calibre normal, permeables. Algunas opacidades nodulares centrolobulillares en vidrio esmerilado y de relleno alveolar en los lóbulos inferiores y segmento medial del lóbulo medio. Superficies pleurales lisas, sin derrame. Corazón de tamaño normal. Arteria pulmonar de calibre conservado. Aorta de calibre y trayecto normales, con escasas placas de ateroma hipodensas en aorta descendente. No se han agregado adenopatías mediastínicas, hiliares ni axilares. Persisten múltiples lesiones óseas de carácter blástico en arcos costales bilaterales, vértebras, humeral y y escapular derechas, que no han variado de tamaño. No se han agregado nuevas lesiones óseas.
Impresión diagnóstica: Múltiples lesiones osteoblásticas de aspecto secundario, que no han variado respecto al control previo. Signos inflamatorios bronquiales en lóbulos inferiores y lóbulo medio.